Hallazgos: Árbol traqueo-bronquial principal permeable, con tubo endotraqueal con extremo distal a 25 mm de la carina. Catéter venoso central derecho con extremo en vena cava superior. Persisten focos de condensación y atelectasias bibasales, de leve menor extensión en el lóbulo inferior izquierdo. Ha aparecido leve derrame pleural bilateral sin signos de complicación. No se observan nódulos sospechosos ni neumotórax. Corazón de tamaño normal. Pericardio sin alteraciones. Grandes vasos mediastínicos de trayecto y calibre normales. No se observan linfonodos mediastínicos aumentados de tamaño. Esqueleto torácico sin lesiones traumáticas ni infiltrativas evidentes. Sonda enteral con extremo distal en bulbo duodenal.
Impresión diagnóstica: Condensación y atelectasias bibasales. Leve derrame pleural bilateral.